Tomografía computada de tórax

Hallazgos:
Árbol tráqueo-bronquial principal permeable. Pulmones bien insuflados, sin imágenes de condensación ni focos de contusión pulmonar. No se observa derrame pleural ni neumotórax. No se evidencia linfonodos mediastínicos aumentados de tamaño. Corazón de tamaño normal, sin derrame pericardico. Grandes vasos mediastínicos de trayecto y calibre normal. El estudio en algoritmo óseo demuestra fractura del extremo distal de la clavícula izquierda, con leve conminución y desplazamiento de los fragmentos. Además se identifica fractura en la base del acromion ipsilateral.

Impresión:
Fracturas de clavícula y acromion izquierdos según lo descrito. Resto del examen sin hallazgos de significado patológico.